Descripción de hallazgos:
Se logra adecuado contraste a nivel de arteria pulmonar y ramas segmentarias. No se observan defectos de llene sugerentes de trombos. Arteria pulmonar a nivel de la bifurcación de calibre normal. Cámaras cardiacas de tamaño normal, sin desviación de septo y con relación VD/VI menor a 1. Árbol tráqueo-bronquial principal permeable. Grandes vasos mediastínicos de trayecto y calibre normal. Pulmones bien insuflados. No se observan nódulos. Atelectasias subsegmentarias en ambas bases. Derrame pleural laminar bilateral. Focos de impactación mucosa en relación a bronquios segmentarios para segmentos basales posterior y lateral del LID y basal posterior del LII. No se observan linfonodos mediastínicos aumentados de tamaño.

Impresión:
Examen negativo para tromboembolismo pulmonar. Atelectasias bibasales subsegmentarias. Focos de impactación mucosa en bronquios de segmentos basales de ambos lóbulos inferiores.